Hallazgos:
Árbol traqueo-bronquial principal permeable. Opacidades parenquimatosas en vidrio esmerilado en todos los lóbulos pulmonares, de predominio periférico. Bandas parenquimatosas subpleurales bibasales. No se observan nódulos sospechosos de malignidad. Pequeño nódulo calcificado de 2 mm en el lóbulo inferior derecho. Superficies pleurales y pericardio sin alteraciones. Corazón de tamaño normal. Grandes vasos mediastínicos de calibre y trayecto conservado. Escasa ateromatosis del arco aórtico. No se identifican adenopatías mediastínicas. Esqueleto torácico sin lesiones óseas traumáticas ni destructivas. Disminución difusa de la densidad del parénquima hepático.

Impresión diagnóstica:
Hallazgos sospechosos de neumonía COVID-19. Esteatosis hepática difusa. Ateromatosis aórtica.